Tomografía computada de tórax

Hallazgos:
Árbol traqueo bronquial principal permeable. Nódulo de 16 mm en el segmento anterior del lóbulo superior izquierdo. Nódulos de 12 y 5 mm en segmento superior del lóbulo inferior derecho. Nódulos de 12 y 4 mm en segmento basal posterior de lóbulo inferior derecho. Nódulos de 15 y 9 mm en segmento basal posterior de lóbulo inferior izquierdo. Nódulo de 5 mm en segmento basal anterior del lóbulo inferior derecho. No observo derrame pleural. Aorta y arteria pulmonar mantienen calibre normal. Corazón de tamaño normal. No observo alteraciones pericárdicas. No observo adenopatías mediastínicas. Como variante anatómica hay una arteria subclavia derecha aberrante de curso retro-esofágico.

Impresión:
Múltiples nódulos pulmonares compatibles con implantes secundarios.